Informe de TC de tórax

Hallazgos:
Tráquea y bronquios principales permeables. Secreciones traqueales. Engrosamiento bronquial difuso. Leve enfisema paraseptal y trazas de enfisema centrolobulillar. Opacidades en vidrio esmerilado subpleurales en las porciones dependientes de los lóbulos superiores e inferiores. Pequeño nódulo calcificado en el segmento superior del lóbulo inferior derecho, benigno. No se observa nódulos de morfología sospechosa. Banda atelectásica en língula. Superficies pleurales sin alteraciones. Corazón de tamaño normal. Stent de la coronaria derecha distal. Calcificaciones coronarias. Leve derrame pericárdico laminar. Grandes vasos mediastínicos de trayecto y calibre normal. Placas de ateroma calcificadas de la aorta y los vasos supraaórticos. No se observan linfonodos aumentados de tamaño. Fracturas costales izquierdas posteriores consolidadas (9ª a 11ª). Pequeña hernia hiatal por deslizamiento. Lesión focal hepática hipodensa en el lóbulo izquierdo de 10 mm, pudiera corresponder a quiste. Calcificación de 3 mm en el seno renal izquierdo.

Impresión:
Enfisema pulmonar. Ateromatosis aortocoronaria y de vasos supraaórticos.